Informe de TC de tórax
Descripción de hallazgos: Tráquea y bronquio fuentes permeables. Se observa área de estenosis en tráquea proximal. Pulmones bien insuflados. Existe lobectomía superior izquierda. En las zonas periféricas de ambos pulmones existe reticulado intralobulillar asociado a vidrio esmerilado y algunas bronquiectasias por tracción. Se observan focos de aumento de densidad en vidrio esmerilado en zonas sin fibrosis, destacando el ubicado en la región superior del pulmón izquierdo que tiene un patrón de distribución centrolobulillar. Se observn nódulos centrolobulillares confluentes en el segmento basal medial del lóbulo inferior derecho. Focos de enfisema en segmentos basales posteriores bilaterales que han aumentado discretamente respecto a estudio previo. No se observa derrame pleural ni neumotórax. No se observan linfonodos aumentados de tamaño. Corazón aumentado de tamaño.
Impresión: Los hallazgos descritos a nivel del parénquima pulmonar corresponden a una enfermedad pulmonar intersticial difusa, con algunos elementos de fibrosis. El patrón centrolobulillar en vidrio esmerilado orienta hacia una bronquiolitis celular infecciosa o alérgica (hipersensibilidad). Cambios post quirúrgicos de lobectomía superior izquierda. Estenosis a nivel de la tráquea proximal.